TC de tórax

Hallazgos:
Vía aérea principal permeable. Opacidades en vidrio esmerilado con engrosamiento septal interlobulillar y algunos focos de condensación, de distribución predominantemente periférica, con compromiso de todos los lóbulos pulmonares en forma bilateral. No se observan nódulos pulmonares sospechosos. No se identifica derrame pleural. Grandes vasos mediastínicos de trayecto y calibre normal. Corazón de tamaño normal, sin derrame pericárdico. Adenopatías paraaórticas de hasta 10 mm y subcarinales de hasta 11 mm. No se observa lesiones óseas de aspecto agresivo. Leve acuñamiento del cuerpo vertebral de T12.

Impresión:
Hallazgos altamente sugerentes de neumonía COVID 19. Adenopatías mediastínicas, posiblemente reactivas. Leve acuñamiento del cuerpo vertebral de T12.